Tomografía computada de tórax
Descripción de hallazgos: Vía aérea principal permeable. Pulmones bien insuflados. Pequeños nódulos centrolobulillares del segmento lateral del lóbulo medio y del segmento anterior del lóbulo inferior derecho, inespecíficos. No se observan focos de condensación. Superficies pleurales y pericardio sin alteraciones. Corazón de tamaño normal. Grandes vasos mediastínicos de calibre y calibre normales. Adenopatías cervicales bajas y axilares bilaterales. Grandes osteofitos no marginales de T5-T6 de T8-T9 y T10-T11. No se observan lesiones traumáticas del esqueleto torácico.
Impresión: Pequeños nódulos centrolobulillares del lóbulo medio y lóbulo inferior derecho, de naturaleza indeterminada, se sugiere controlar. Adenopatías cervicales bajas y axilares bilaterales.